Tomografía computada de tórax
Hallazgos: Tubo de traqueostomía ingresando a nivel supraesternal, con extremo distal en las partes blandas del mediastino superior. La tráquea a este nivel muestra una discontinuidad de su pared anterior. No se identifican colecciones. Rodeando la tráquea superior y la laringe inferior, se observa un tejido con densidad de partes blandas, que realza en forma homogénea tras la administración de medio de contraste, y se extiende hacia el tejido adiposo del mediastino superior, compatible con aglomerado de adenopatías, paratraqueales superiores. Opacidades en vidrio esmerilado, asociado a algunas áreas de relleno alveolar, que comprometen ambos lóbulos inferiores, de mayor magnitud a derecha, y el segmento lateral del lóbulo medio. No se identifican nódulos sospechosos. No se observa derrame pleural ni neumotórax. Corazón de tamaño normal. No hay derrame pericárdico. Grandes vasos mediastínicos de trayecto y calibre normales. Reservorio de quimioterapia en la región infraclavicular derecha, con catéter cuyo extremo distal está en vena cava superior. Esqueleto torácico sin lesiones traumáticas ni infiltrativas evidentes. Múltiples imágenes nodulares hipovasculares que comprometen el parénquima hepático de hasta 6 cms en el segmento VI.
Impresión: Traqueostomía mal posicionada. Signos de bronquiolitis infecciosa de lóbulos inferiores y lóbulo medio. Adenopatías mediastínicas, posiblemente neoplásicas. Múltiples imágenes nodulares hipovasculares que comprometen el parénquima hepático, sugerentes de implantes secundarios. NOTA: se informan hallazgos a médico de urgencia.